Tomografía computada de tórax

Hallazgos:
Cambios postquirúrgicos de cirugía revascularización miocárdica con líquido, leve cantidad de contenido hemático y burbujas de gas en el mediastino anterior. Tubos de drenaje subxifoideos bien situados. Electrodos epicárdicos adyacentes. Se objetiva LIMA a la DA y un by-pass aorta coronario a rama arterial de pared VI. Corazón levemente aumentado de tamaño. Arteria pulmonar de calibre normal, permeables. Aorta de calibre y trayecto normales, con placa ateroma blandas en algunas parcialmente calcificada las paredes, que comprometen tronco vasculares supraaórticos. Placas de ateroma irregular en cayado. Cambios quirúrgicos de cánula en aorta ascendente. Catéter venoso subclavio derecho con extremo distal en vena cava superior. VCS permeable. No se identifican adenopatías mediastino. Escaso enfisema de las partes blandas cervical y anterior del tórax. Cerclaje esternales continuos. Tráquea y bronquios permeables. Leve derrame pleural bilateral. Atelectasia de segmentos basal posterior de ambos lóbulos inferiores. Surtas metálicas esternales sin signos de dehiscencia.

Impresión:
Cambios postquirúrgicos de cirugía revascularización miocárdica reciente. Leve derrame pleural bilateral. Atelectasias pulmonares bibasales.